Informe de TC de tórax
Descripción de hallazgos: Árbol traqueo-bronquial principal permeables. Pulmones sin focos de condensación ni nódulos pulmonares sospechosos. Superficies pleurales y pericárdico sin alteraciones. Corazón de tamaño normal. Grandes vasos mediastínicos de trayecto y calibre normales. No se observan linfonodos mediastínicos aumentados de tamaño. Esqueleto torácico sin lesiones infiltrativas. Cambios de aspecto secuelar o bien congénito del cuarto arco costal anterior derecho, sin cambios.
Impresión diagnóstica: Examen sin evidencia de diseminación torácica de primario conocido.